HALLAZGOS:
Árbol traqueo-bronquial principal permeable. Parénquima pulmonar sin imágenes de condensación. Finas opacidades periféricas en banda en lóbulo superior derecho y lóbulos inferiores, de aspecto atelectásico. No se observa derrame pleural ni neumotórax. Grandes vasos mediastínicos de calibre y trayecto conservados. Calcificaciones parietales de aorta descendente. No se observa linfonodos mediastínicos aumentados de tamaño. Corazón de tamaño normal. No se observan lesiones del esqueleto torácico en algoritmo de reconstrucción óseo. Imagen focal hepática derecha hipodensa de 7 mm, posiblemente quística.

IMPRESIÓN DIAGNÓSTICA:
Fenómenos atelectásicos bilaterales. Ateromatosis cálcica aórtica.